Tomografía computada de tórax
Hallazgos: Vía aérea principal permeable. Discreta dilatación cilíndrica basal derecha. No se observa focos de condensación ni nódulos pulmonares de carácter sospechoso. Patrón reticular pulmonar bilateral periférico de predominio basal, con aisladas bronquiolectasias por tracción, sin panalización. Bandas atelectásicas en el lóbulo medio. No se observa derrame pleural ni nódulos en la superficie pleural. Grandes vasos mediastínicos permeables y de calibre normal, con placas de ateroma hipodensas parietales en la aorta. Corazón de tamaño conservado, no se observa derrame pericárdico. Calcificaciones coronarias. Linfonodos mediastínicos normales. Pequeño nódulo hipodenso tiroideo izquierdo. Sin lesiones óseas de carácter destructivo.
Impresión: Signos de enfermedad pulmonar intersticial, con patrón indeterminado. Ateromatosis aortocoronaria. Pequeño nódulo tiroideo izquierdo.